Informe de TC de tórax
Descripción de hallazgos: Árbol tráqueo bronquial principal permeable. Engrosamiento de las paredes bronquiales en forma difusa. Nódulos centrolobulillares, algunos con distribución en árbol en brote, bilaterales, comprometiendo todos los lóbulos pulmonares, mayor a derecha. Se asocia a algunas áreas de relleno alveolar especialmente en los segmentos basal lateral del LID y posterior del lóbulo superior derecho. Superficies pleurales y pericardio sin alteraciones. Derrame pleural laminar izquierdo. Corazón de tamaño normal. Prótesis valvular aórtica. Grandes vasos mediastínicos de trayecto conservado. Dilatación del tronco de la arteria pulmonar, mide 37 mm. de diámetro. Ateromatosis aórtica calcificada, con compromiso de troncos supraaórticos y arterias coronarias. Linfonodos mediastínicos subcarinales, paratraqueales derechos, prevasculares, cervicales inferiores e hiliares derechos de hasta 9 mm. Suturas de esternotomía metálicas continuas. Aumento de densidad difusa del esqueleto torácico. Lesiones osteolíticas en cuerpos vertebrales en T7, T8 y la de mayor tamaño en L1.
Impresión: Nódulos centrolobulillares y opacidades de relleno alveolar bilaterales de aspecto inflamatorio-infeccioso. Dilatación del tronco de la arteria pulmonar. Ateromatosis aórtica, con compromiso de troncos supraaórticos y arterias coronarias. Aumento de densidad difuso de los cuerpos vertebrales del esqueleto torácico. Lesiones osteolíticas en cuerpos vertebrales dorsales y lumbares.